TOMOGRAFÍA COMPUTADA DE TÓRAX
DESCRIPCIÓN DE HALLAZGOS: Árbol traqueo bronquial principal permeable. Engrosamiento bilateral de las paredes bronquiales. Escasos fenómenos de impactación mucosa de vía aérea periférica. Pulmones adecuadamente insuflados, sin imágenes de condensación ni nódulos sospechosos. Se observa en el segmento posterior del lóbulo superior derecho un área de patrón reticulado vista en examen previo, en relación con pequeña área de prominencia del tejido adiposo pleural, sin cambios. Bronquiolectasias aisladas en el lóbulo inferior derecho, también sin cambios. Superficies pleurales y pericardio sin alteraciones. Corazón de tamaño normal. Grandes vasos mediastínicos de trayecto y calibre normal. Algunas placas ateromatosas hipodensas aórticas y en troncos supraaórticos., de superficie irregular en el arco aórtico. Adenopatía paratraqueal derecha inferior, mide 12 mm de diámetro menor. Linfonodos cervicales inferiores bilaterales de hasta 15 mm a derecha. No se observa otros linfonodos mediastínicos aumentados de tamaño. Esqueleto torácico sin lesiones traumáticas ni destructivas evidentes.
IMPRESIÓN: Adenopatías paratraqueal inferior derecha y cervicales inferiores, inespecíficas, no presentes en examen previo.